TOMOGRAFÍA COMPUTADA DE TÓRAX
DESCRIPCIÓN DE HALLAZGOS: Examen con buena opacificación de la arteria pulmonar y sus ramas. No se observan defectos de llene en el árbol arterial pulmonar sugerentes de trombos. Tronco de la arteria pulmonar de 20 mm de diámetro, de calibre normal. Cámaras cardiacas de tamaño conservado, con relación VD/VI < 1. Pericardio sin alteraciones. Grandes vasos mediastínicos de calibre y trayecto normales. No se observan focos de condensación ni nódulos sospechosos. No se observa derrame pleural. No se observan linfonodos mediastínicos de tamaño aumentado. Esqueleto torácico sin lesiones destructivas.
IMPRESIÓN DIAGNÓSTICA: Examen sin hallazgos sugerentes de TEP.